TC de tórax
Hallazgos: Árbol tráqueo-bronquial principal permeable. No se observan imágenes de condensación ni nódulos sospechosas. Tenues retículo subpleural posterior bilateral, probablemente por hipoventilación. Superficies pleurales y pericardio sin alteraciones. No se observa derrame pleural. Corazón de tamaño normal. Grandes vasos mediastínicos de trayecto y calibre normales. Ateromatosis aórtica y coronaria. No se observa linfonodos mediastínicos aumentados de tamaño. No se observan lesiones de carácter agresivo en el esqueleto torácico. Pequeña hernia hiatal por deslizamiento.
Impresión: Ateromatosis aórtica y coronaria. Pequeña hernia hiatal.